Tomografía computada de tórax

Hallazgos:
Árbol traqueo-bronquial principal permeable. Han aparecido algunos tapones mucosos en los lóbulos inferiores. Persisten opacidades en vidrio esmerilado de distribución central y periférica que comprometen los lóbulos superiores, con mayor compromiso del lóbulo superior derecho, sin cambios significativos. No se observa focos de condensación. Retículo periférico en lóbulo medio, língula y lóbulos inferiores, asociado a algunas bronquiectasias y bronquiolectasias por tracción, más evidente en lóbulo medio. No se observa panal. Enfisema centrolobulillar aislado en el lóbulo superior derecho. Superficies pleurales y pericardio sin alteraciones. Grandes vasos mediastínicos de trayecto y calibre normales. Placas calcificadas aisladas en aorta torácica. Linfonodo paratraqueal superior derecho de 12 mm. Resto de los linfonodos mediastínicos de tamaño normal. Fractura de aspecto antiguo de clavícula izquierda. Leve acuñamiento de T11.

Impresión diagnóstica:
Signos de enfermedad pulmonar intersticial leve, con algunos elementos de fibrosis. El patrón de vidrio esmerilado bilateral sobreagregado puede corresponder a exacerbación o a infección y, dentro de estas últimas, se deben incluir en el diagnóstico diferencial agente oportunista. Pequeña adenopatía paratraqueal superior derecha, inespecífica. Ateromatosis aórtica.